DESCRIPCIÓN DE HALLAZGOS: Árbol traqueo-bronquial principal permeable. Algunos focos de relleno alveolar bibasales, de predomonio a derecha donde se observa broncograma aéreo. Atelectasias subsegmentarias en el LM. No se observa nódulos sospechosos. Superficies pleurales y pericardio sin alteraciones. Corazón de tamaño normal. Grandes vasos mediastínicos de trayecto y calibre normales. No se observan linfonodos mediastínicos aumentados de tamaño. Esqueleto torácico sin lesiones traumáticas ni infiltrativas evidentes.
IMPRESIÓN: Focos de relleno alveolar en ambas bases pulmonares, de predominio a derecha que impresionan de origen inflamatorio infeccioso.